TC de tórax
Hallazgos: Árbol tráqueo-bronquial principal permeable. Grandes vasos mediastínicos de trayecto y calibre normal. Pulmones bien insuflados, sin imágenes de condensación. 2 nódulos en el LM de 4 y 3 mm en el segmento lateral. Finas bandas atelectásicas basales en ambos lóbulos inferiores. No se observa derrame pleural. No se observa linfonodos mediastínicos aumentados de tamaño. Corazón de tamaño normal. Estudio con ventana ósea no demuestra lesiones óseas traumáticas ni destructivas.
Impresión diagnóstica: Nódulos pulmonares derechos de naturaleza indeterminada.